Tomografía computada de tórax

Hallazgos:
Adquisición en espiración y artefacto de movimiento respiratorio, que disminuye la calidad de imagen. Vía aérea principal permeable, con abundantes secreciones traqueales. Derrame pleural bilateral moderado, con densidad de agua, no loculado. Atelectasia parcial de los lóbulos inferiores, mayor a izquierda. Leve engrosamiento septal liso pulmonar bilateral. Grandes vasos mediastínicos permeables. Calcificaciones parietales aórticas y en troncos supraaórticos. Aumento de densidad de las partes blandas de la región cervical inferior, mayores a derecha, que determina compresión de la vena yugular interna. No se observa colecciones líquidas. Corazón de tamaño normal. Extensas calcificaciones en el anillo mitral y en arterias coronarias. Mínima cantidad líquido pericárdico. No se observaron adenopatías. Sonda enteral avanzada a estómago. Sin lesiones óseas de carácter agresivo. Catéter yugular izquierdo con extremo distal en vena braquiocefálica izquierda.

Impresión:
Derrame pleural bilateral moderado. Signos de edema pulmonar. Ateromatosis aortocoronaria. Aumento de densidad de las partes blandas cervicales inferiores, mayor a derecha, que puede ser de origen inflamatorio o corresponder a hematoma.